Informe de TC de tórax
Hallazgos: No se observan defectos de llene en el territorio vascular pulmonar. El tronco de la arteria pulmonar mide 23 mm. Corazón aumentado de tamaño a expensas del ventrículo izquierdo. La relación ventrículo derecho - ventrículo izquierdo es menor de 1. La aorta ascendente mide 28 mm y la descendente mide 22 mm. Linfonodos mediastínicos de tamaño normal. Pericardio sin alteración. Tráquea y bronquios permeables. Bandas atelectásicas basales izquierdas. Focos de consolidación pulmonar en segmentos basales, en ambos lóbulos inferiores. No se observa derrame pleural.
Impresión diagnóstica: Sin evidencias de tromboembolismo. Focos de consolidación pulmonar basal bilateral, sugerente de neumonia.